TC de tórax
Descripción de hallazgos: Derrame pleural bilateral de moderada cuantía. Aumento de grosor del intersticio axial peribronco vascular. En ambos pulmones se observan algunas zonas de atenuación en vidrio esmerilado y algunos septos engrosados que sugieren aumento de grosor del intersticio periférico. Condensación de ambos lóbulos inferiores adyacente al derrame pleural. Impresiona corresponder a atelectasia pasiva secundario al derrame pleural. Cámaras cardíacas aumentadas de tamaño.
Impresión: La asociación de hallazgos descritos sugieren un cuadro de congestión pulmonar.